Tomografía computada de tórax

Hallazgos:
Tráquea y bronquio fuente izquierdo permeables. Extensa masa pulmonar derecha de límites mal definidos, que compromete el lóbulo inferior y la región central, con invasión del lumen del bronquio lobar inferior y compromiso de las estructuras vasculares arteriales y venosas del lóbulo inferior. Marcado aumento de grosor del intersticio axial peribroncovascular central y periferico rodeando todas las estructuras bronquiales derechas. Aumento de grosor del intersticio periferico en todo el pulmon derecho y en el lóbulo inferior izquierdo. Linfonodos supraclaviculares derechos, paratraqueales superiores e inferiores bilaterales, prevasculares, subaórticos, subcarinales, periesofágicos, periaórticos y paracardíacos derechos aumentados de tamaño, los mayores en la región paratraqueal inferior derecha de hasta 15 mm. Moderado a severo derrame pleural derecho. No se observa neumotórax. Grandes vasos mediastínicos de calibre conservado, con placas de ateroma parietales calcificadas aórticas y en tronco supraaórticos. Defecto de llene en rama arterial subsegmentaria basal posterior del lóbulo inferior izquierdo, compatible con trombo. Corazón levemente aumentado de tamaño. Dispositivo marcapasos en pared torácica anterior izquierda con electrodo en rama tributaria del seno coronario. Alambres de cerclaje esternales que impresionan continuos. Múltiples imágenes escleróticas en cuerpos vertebrales, esternón, escápulas y arcos costales bilaterales.

Impresión:
Masa pulmonar derecha de aspecto neoplásico, con signos sugerentes de linfantigis carcinomatosa, adenopatías mediastínicas e hiliares bilaterales y lesiones escleróticas del esqueleto torácico, compatibles con implantes secundarios. Extenso derrame pleural derecho Cardiomegalia. Tromboembolismo pulmonar subsegmentario izquierdo.